Tomografía computada de tórax

Hallazgos:
Aorta torácica de calibre y trayecto conservados en todos sus segmentos. Segmento Medida (mm) Anillo valvular aórtico 25 x 20 Porción sinusal 31 x 30 x 31 Unión sino-tubular 29 x 29 Aorta ascendente proximal 33 x 33 Aorta ascendente distal 32 x 30 Arco aórtico transverso 27 x 28 Arco aórtico distal 28 x 26 Istmo 24 x 24 Aorta descendente 25 x 25 Aorta infradiafragmática 25 x 25 Aorta a la altura del tronco celíaco 24 x 27 Aorta a la altura de la arteria mesentérica superior 25 x 26 Aorta a la altura de las arterias renales 21 x 22 Aorta infrarrenal 22 x 22 Medidas de la aorta: Se identifica saliente de perfil de morfología sacular por la curvatura menor en la unión entre el arco y la aorta descendente, que mide 22 x 19 mm , con su lumen casi completamente trombosado, que se corresponde con una imagen de úlcera visible en estudio previo, y ha aumentado de tamaño. No se observan trombo en el lumen de la aorta torácica. Enfermedad ateromatosa difusa a severa de la coronaria nativas. Se demostró puentes aortocoronarios permeables para la CD, y DA. Extensas ateromatosis mixta de aorta torácica y abdominal. Origen común de la arteria carótida izquierda y tronco braquiocefálico. Leve ateromatosis mixta de vasos supra-aorticos. Arteria pulmonar de 33 mm de diámetro. Corazón aumentado de tamaño a expensas del ventrículo derecho. Ateromatosis cálcica arterias coronarias. Linfonodos mediastínicos de tamaño normal. Superficies pleurales y pericardio sin alteraciones. Árbol traqueo-bronquial principal permeable. Bronquiectasias por tracción en lóbulo inferior derecho asociadas pequeñas áreas de retículo y vidrio esmerilado, similar a examen previo. Opacidad de vidrio esmerilado en el segmento lingular inferior. Nódulo calcificado de 5 mm en el lóbulo inferiores izquierdo, sin cambios. Esqueleto torácico sin lesiones traumáticas actuales ni destructivas. Espondilosis dorsal. Alambres de esternotomía continuos.

Impresión diagnóstica:
Úlcera penetrante trombosada en el istmo aórtico, de mayor tamaño respecto a tomografía del año 2015. No se demostró trombosis intraluminal aórtica. Extensa ateromatosis aórtica, de vasos supraaórticos y arterias coronarias. Dilatación de arteria pulmonar probablemente segundaria a hipertensión pulmonar. Cardiomegalia. Opacidades pulmonares en Vidrio esmerilado en la língula, probablemente de naturaleza inflamatoria. Bronquiolectasias asociado pequeña zonas de retículo en el lóbulo inferior, sin cambios respecto estudio previo.